TC de tórax

Descripción de hallazgos:
Examen técnicamente adecuado, con buena opacificación de la arteria pulmonar y sus ramas. No se observan defectos de llene en el árbol arterial pulmonar compatibles con trombos de tipo agudo ni crónico. Tronco de la arteria pulmonar de 34 mm de diámetro, bruscos cambios de calibre de arterias segmentarias pulmonares. Dilatación de vena cava inferior y venas hepáticas. Corazón aumentado de tamaño, con dilatación de las cámaras derechas y de la aurícula izquierda. No identifico derrame pericárdico. Como variante anatómica se identifica una arteria subclavia derecha aberrante de trayecto retroesofágico. No se observan linfonodos mediastínicos aumentados de tamaño. Pequeña adenopatía diafragmática anterior derecha de 7 mm. Moderado derrame pleural bilateral, mayor a derecha, sin signos de complicación. Árbol traqueo-bronquial principal permeable. No identifico imágenes de condensación. Nódulo solido, ovalado, bien circunscrito, de 12 mm en el segmento basal anterior del lóbulo inferior derecho, en íntimo contacto con la pleura diafragmática. Esqueleto torácico sin lesiones de aspecto agresivo. Secuelas de fracturas del quinto y sexto arco costales anteriores izquierdos.

Impresión diagnóstica:
Examen sin evidencias de tromboembolismo pulmonar. Algunos signos tomográficos de hipertensión pulmonar. Cardiomegalia. Nódulo pulmonar basal derecho, indeterminado. Moderado derrame pleural bilateral.